TC de tórax

Hallazgos:
Árbol tráqueo-bronquial principal permeable. Grandes vasos mediastínicos de trayecto y calibre normal. Escasas placas calcificadas en las paredes del arco aórtico. Bandas parenquimatosas densas en ambos lóbulos superiores y lóbulo medio, con distorsión de los bronquios adyacentes y signos de disminución de volumen. Pequeño nodulo pulmonar de naturaleza indeterminada, sin cambios. No se observa derrame pleural. Discreto aumento de tamaño de algunos linfonodos paratraqueales superiores bilaterales (de 3 a 5 mm y de 7 a 12 mm). Corazón de tamaño normal. Mastectomía bilateral. Cateter de quimioterapia con su extremo distal en tronco venoso braquiocefálico izquierdo.

Impresión diagnóstica:
Las imágenes de los lóbulos superiores y lóbulo medio son compatibles con cambios postactínicos. Discreto aumento de tamaño de linfonodos mediastínicos paratraqueales.